TC de tórax

Hallazgos:
Examen técnicamente adecuado, con buena opacificación de la arteria pulmonar y sus ramas. No se observan defectos de llene en el árbol arterial pulmonar compatibles con trombos. Tronco de la arteria pulmonar de 28 mm de diámetro. Dilatación severa de la aurícula izquierda. Aorta torácica de calibre normal, no observo dilatación de arterias bronquiales. Leve ateromatosis parcialmente calcificada aórtica. Adenopatías paratraqueales superiores e inferiores derechas y subcarinales de hasta 12 mm, como también axilares y supraclaviculares. Derrame pleural laminar. Pericardio fino. Árbol traqueo-bronquial principal permeable. Enfisema paraseptal y trazas de enfisema centrolobulillar. Opacidades en vidrio esmerilado mal definidas bilaterales, de predominio basal, Marcado engrosamiento liso de los septos interlobulilares e intersticio peribroncovascular. No se observa nódulos de aspecto sospechosos. Esqueleto torácico sin evidencias de lesiones traumaticas ni destructivas.

Impresión:
Examen negativo para tromboembolismo pulmonar. Signos de edema pulmonar intersticial, dilatación severa de aurícula izquierda, leve derrame pleural. Adenopatías mediastinicas, supraclaviculares y axilares. Leve enfisema pulmonar